TC de tórax
Hallazgos: Examen técnicamente adecuado, con buena opacificación de la arteria pulmonar y sus ramas. No se observan defectos de llene en el árbol arterial pulmonar compatibles con trombos. Tronco de la arteria pulmonar mide 27 mm de diámetro. Cámaras cardiacas de tamaño conservado, con relación VD/VI < 1. Ateromatosis calcificada de vasos coronarios. Resto de grandes vasos mediastínicos de calibre normal. Placas ateromatosas calcificadas aórticas. Superficies pleurales y pericardio sin alteraciones. Árbol traqueo-bronquial principal permeable. No se observa imágenes de condensación ni nódulos sospechosos. Atelectasias subsegmentarias en língula, lóbulo medio y segmentos basales posteriores de los lóbulos inferiores. No se observan linfonodos mediastínicos aumentados de tamaño. Imágenes hipodensas con trabeculado interno en cuerpos vertebrales de C7 y T10, sugerentes de hemangiomas vertebrales. No se identifican lesiones traumáticas ni infiltrativas evidentes. Pequeña hernia hiatal. Diminución difusa de los coeficientes de atenuación del hígado.
Impresión diagnóstica: Examen sin evidencias de tromboembolia pulmonar. Ateromatosis aorto coronaria. Esteatosis hepática.